Tomografía computada de tórax

Hallazgos:
Tráquea y bronquios permeables, de calibre conservado. Parénquima pulmonar de estructura normal, sin focos de condensación, ni nódulos sospechosos. Superficies pleurales normales, sin derrame. Grandes vasos del mediastino y corazón sin cambios. Linfonodos hiliares y mediastínicos de tamaño normal. No se observan adenopatías supraclaviculares o axilares. No se observan signos de lesión ósea destructiva.

Impresión diagnóstica:
Examen sin hallazgos sugerentes de diseminación secundaria en el tórax.